Descripción de hallazgos:
Árbol traqueo-bronquial principal permeable. Tubo endotraqueal con el extremo distal a 28 mm de la carina. Se han instalado 2 tubos de drenaje pleural ingresando por el quinto y noveno espacios pleurales derechos, con los extremos distales ubicados en el aspecto posterior y ápex del lóbulo superior ipsilateral respectivamente. Leve neumotórax derecho. No ha aparecido derrame pleural. No se observan imágenes de condensación ni nódulos sospechosos. Disminución de las pequeñas opacidades en vidrio esmerilado en el segmento superior del lóbulo inferior izquierdo. Persisten atelectasias subsegmentarias del segmento apical del lóbulo superior derecho, con algunas bronquectasias, de aspecto cicatricial. Corazón de tamaño normal. Calcificaciones en vasos coronarios. Grandes vasos mediastínicos de trayecto y calibre normales. Leve ateromatosis cálcica aórtica y de vasos supraaórticos. Extenso proceso inflamatorio cérvico torácico con formación de una colección parcialmente delimitada periesofágica en el mediastino visceral que compromete caudal a la carina hasta nivel de venas pulmonares superiores, su espesor ha aumentado con respecto al estudio precedente, especialmente en su segmento más caudal. Se ha instalado una sonda enteral con el extremo distal en la primera porción del duodeno. No se observan linfonodos mediastínicos aumentados de tamaño. Leve enfisema de las partes blandas torácicas derechas. Tiroides aumentada de tamaño, sin cambios. Esqueleto torácico sin lesiones de aspecto agresivo.

Impresión:
Leve neumotórax derecho. Mediastinitis descendente con formación de una colección, la cual ha aumentado levemente su espesor con respecto a control previo, manteniendo similar extensión craneocaudal (tipo IIb de la clasificación de Endo). Resto del examen sin cambios significativos.